Tomografía computada de tórax
Hallazgos: Árbol tráqueo-bronquial principal permeable. Pulmones sin imágenes de condensación. Nódulos pulmonares de 2 mm en el segmento apicoposterior (imagen 64) y de 5 mm en segmento anterior del lóbulo superior izquierdo (imagen 118), sin cambios significativos. No han aparecido nuevos nódulos. Grandes vasos mediastínicos de trayecto y calibre normal. No se observa derrame pleural ni pericárdico. No se observa linfonodos mediastínicos ni axilares aumentados de tamaño. Corazón de tamaño normal. Esqueleto óseo sin evidencia de lesiones traumáticas ni infiltrativas. Reservorio de quimioterapia en región superior izquierda del tórax con catéter con su extremo distal en vena cava superior.
Impresión diagnóstica: Pequeños nódulos pulmonares izquierdos sin cambios respecto al examen previo.